TOMOGRAFÍA COMPUTADA DE TÓRAX
ANTECEDENTES CLÍNICOS: Obs fibrosis pulmonar.
HALLAZGOS: Tráquea y bronquios permeables. No se observan focos de condensación ni nódulos sospechosos. Banda parenquimatosa de aspecto cicatricial en el ápice derecho. Bronquiectasias aisladas superiores derechas. Signos de enfermedad pulmonar intersticial inicial caracterizado por retículo periférico, tenue aumento atenuación en vidrio esmerilado y algunas bronquiolectasias por tracción. No se observan evidentes imágenes de panalización. No se observan signos sugerentes de atrapamiento aéreo. Superficies pleurales normales, sin derrame. Aorta torácica y arteria pulmonar de calibre conservado. Placas de ateroma calcificadas en la pared aórtica y en arterias coronarias. Corazón de tamaño normal. No se observan adenopatías hiliares o mediastínicas. Aumento de tamaño del lóbulo tiroideo derecho con un nódulo que se proyecta a el tórax. Estructura ósea sin lesiones destructivas o infiltrativas. .
IMPRESIÓN: Signos de enfermedad pulmonar intersticial inicial. Leves cambios cicatriciales apicales derechos. Aterosclerosis aórtica y coronaria. Bocio nodular derecho.